Informe de TC de tórax
Hallazgos: Aorta ascendente de morfología y calibre normal. Inmediatamente distal a la emergencia de la subclavia izquierda se observa una endoprótesis que se extiende hacia distal por la aorta descendente y que llega hasta la altura de la bifurcación de la arteria pulmonar. En la región proximal se observa trombosis en el lumen falso a la altura del cayado aórtico. En el anclaje inferior de esta endoprótesis, se observa una comunicación amplia entre el lumen verdadero y el lumen falso, a modo de un endoleak, aunque en este punto ya existía un lúmen falso en exámenes anteriores. En este punto es donde la aorta presenta mayor diámetro. El máximo diámetro aórtico es de 4,9 cm. No se observa signos de rotura. Inmediatamente distal a la zona descrita hay un trombo en el lumen falso y luego una disección aórtica clásica con flap de disección. La arteria renal derecha y la arteria mesentérica nacen del lumen verdadero así como también el tronco celiáco. La arteria renal izquierda nace del lumen falso. Todas ellas están permeables. Corazón de tamaño normal. Linfonodos mediastinicos prominentes, no mayores de 1 cm. Condensación atelectásica en los lóbulos inferiores.
Impresión diagnóstica: Disección aórtica tipo B operada. Endoprótesis de aorta descendente. Amplia comunicación del lumen verdadero y el lumen falso adyacente al extremo distal de la prótesis. No se observan signos de rotura aórtica.